INFORME DE TC DE TÓRAX

DESCRIPCIÓN DE HALLAZGOS:
Gran hernia diafragmática derecha, descrita en estudio de abdomen, que ocupa gran parte del hemitórax derecho, determinando atelectasias pasivas que compromete gran parte del lóbulo medio y los segmentos basales del lóbulo inferior derecho, además desplaza cámaras cardíacas.Atelectasias subsegmentarias basales izquierdas. No se identifican imágenes de condensación ni nódulos sospechosos. Tráquea permeable. Marcada disminución de calibre del bronquio lobar superior, medio e inferior izquierdos, por compresión herniaria. Leve derrame pleural derecho. Corazón de tamaño normal. Pericardio sin alteraciones. Ateromatosis cálcica coronaria. Grandes vasos mediastínicos de calibre normales. Como variante anatómica se identifica origen común de la arteria carótida interna izquierda y tronco braquiocefálico. Leve ateromatosis cálcica del arco aórtico de origen de la subclavia izquierda. Desplazamiento del mediastino por parte de hernia derecha hacia el lado contralateral. No se observan linfonodos mediastínicos aumentados de tamaño. Esqueleto torácico sin lesiones.

IMPRESIÓN DIAGNÓSTICA:
Gran hernia diafragmática derecha que determina atelectasias de predominio a derecha, disminución de calibre de los bronquios lobares derechos y desplazamiento mediastínico contralateral, según lo descrito. Leve derrame pleural derecho. Ateromatosis cálcica del arco aórtico, origen de la subclavia izquierda y de vasos coronarios.